INFORME DE TC DE TÓRAX

HALLAZGOS:
Tráquea permeable. Ocupación por contenido hipodenso del bronquio fuente y los bronquios lobares a derecha. Sólo se encuentra permeable el bronquio para el segmento anterior del lóbulo superior derecho y hay ocupación de los bronquios segmentarios del segmento apical de dicho lóbulo. También hay contenido en el bronquio para el segmento basal posterior del lóbulo inferior izquierdo. Atelectasia casi completa del pulmón derecho. Sólo se encuentra ventilado parte del lóbulo superior. Fenómenos atelectásicos posteriores en el lóbulo inferior izquierdo. Extenso derrame pleural derecho, con engrosamiento y realce pleural. Leve derrame pleural izquierdo. No se observa neumotórax. Grandes vasos mediastínicos de calibre conservado, con placas de ateroma calcificadas parietales aórticas y en troncos supraaórticos. Corazón de tamaño normal. Calcificaciones en arterias coronarias. Linfonodos mediastínicos de hasta 8 mm en la región paratraqueal inferior derecha. Disminución de altura de cuerpos vertebrales T11 y T12.

IMPRESIÓN DIAGNÓSTICA:
Atelectasia del pulmón derecho con signos de obstrucción bronquial, posiblemente por secreciones. Derrame pleural derecho severo complicado. Derrame pleural leve a izquierda. Ateromatosis cálcica aortocoronaria y de troncos supraaórticos.